INFORME DE TC DE TÓRAX
DESCRIPCIÓN DE HALLAZGOS: Tráquea y bronquios principales permeables. Signos de lobectomía inferior derecha. Clips quirúrgicos en el hilio derecho. Pulmones bien insuflados, sin imágenes de condensación. Extenso enfisema pulmonar paraseptal y centrolobulillar, con algunas bulas de hasta 5 cm en el lóbulo inferior izquierdo. Atelectasias subsegmentarias bilaterales. No se observa derrame pleural ni neumotórax. Grandes vasos mediastínicos de trayecto y calibre normales. Placas de ateroma calcificadas parietales aórticas. Corazón de tamaño normal. Signos de cirugía de revascularización miocárdica. Hernia hiatal por deslizamiento. Enfisema mediastínico y extenso enfisema subcutáneo toracoabdominal y de región cervical. Neumoperitoneo.
IMPRESIÓN: Enfisema subcutáneo cervical y toracoabdominal. Enfisema mediastínico. Neumoperitoneo. Enfisema pulmonar. Signos de lobectomía inferior derecha. Ateromatosis cálcica aórtica.